INFORME DE TC DE TÓRAX

HALLAZGOS:
Dos endoprótesis vasculares que cubren desde el tercio medio del segmento ascendente hasta tercio medio de la descendente aorta toráxica, se superponen en el arco. No se ve filtración de contraste periprotesica. El diámetro maximo se alcanza en el arco proximal y es de 4,9 cm. no se ve flap de diseccion. Oclusion del origen de troncos supraaórticos. Puente con prótesis desde aspecto anterior la aorta ascendente proximal a la carotida comun izquierda y tronco braquiocefalico derecho, ambos amplios y permeables. La subclavia izquieda se contrasta por flujo colateral. Puente aortocoronario a la descendente anterior, permeable. Arterias coronarias con calcificaciones parietales. Arteria pulmonar discretamente aumentada de calibre, mide hasta 3,2 cm. No se identifican imágenes endoluminales sugerentes de trombos. Lobectomia del lobulo superior izquierdo con importante distorsión de trayecto y diámetro bronquial del lobar inferior, que muestra una estenosis importante. Enfisema paraseptal y centrolobulillar moderado de predominio en lobulos superiores. Nodulo en “vidrio esmerilado” visualizado en segmento basal lateral izquierdo examen previo se mantiene sin cambios, mide 8 mm. No se identifican focos de condensación. No se identifica derrame pleural ni neumotórax. No se observan linfonodos mediastinicos aumentados de tamaño.

IMPRESIÓN:
Control satisfactorio de aneurisma aortico tratado con endoprotesis. Puentes a tronco arterial derecho y carotida izquierda permeables. Nodulo en vidrio esmerilado del pulmon izquierdo, estable. Enfisema pulmonar, broncoesterosis posquirurgica izquierda, sin cambios. Signos de hipertensión pulmonar.